TC DE TÓRAX
HALLAZGOS: Árbol tráqueo-bronquial principal permeable. Grandes vasos mediastínicos de trayecto y calibre normal. Tronco de la arteria pulmonar de 26mm de diámetro. Pulmones sin imágenes de condensación ni nódulos. Atelectasia subsegmentaria basal izquierda. No se observa derrame pleural. No se observa linfonodos mediastínicos aumentados de tamaño. Pequeño linfonodo de la cadena mamaria interna izquierda de 4mm. Linfonodo axilar izquierdo de 19mm de morfología normal. Corazón de tamaño normal. En ventana ósea no se evidencian lesiones infiltrativas ni traumáticas.
IMPRESIÓN: Examen sin hallazgos patológicos.